Tomografía computada de tórax

Hallazgos:
Árbol traqueo-bronquial principal permeable. No se observa focos de condensación ni nódulos pulmonares sospechosos. Banda atelectásica subsegmentaria en el lóbulo inferior izquierdo. Pericardio sin alteraciones No se identifican engrosamientos pleurales significativos en control actual. Corazón de tamaño normal. Grandes vasos mediastínicos de calibre y trayecto normales. No se observan linfonodos mediastínicos ni axilares aumentados de tamaño. No se identifican adenopatías en cadenas mamarias internas. Numerosas lesiones óseas escleróticas en el cuerpo del esternón, en los arcos costales 8°,y 9° izquierdos, y en vértebras cervicales bajas y dorsales medias, con aplastamiento del cuerpo vertebral C7, ya presentes en el estudio previo. Reservorio de quimioterapia en la región pectoral izquierda, y catéter con extremo distal en la vena cava superior.

Impresión:
Control de cáncer de mama, con lesiones óseas compatibles con implantes secundarios, sin variaciones significativas. No han aparecido nódulos pulmonares sospechosos.